INFORME DE TC DE TÓRAX
DESCRIPCIÓN DE HALLAZGOS: Tráquea y bronquios principales permeables. Nódulo calcificado de la língula, benigno. No se observan condensaciones ni nódulos pulmonares sospechosos. Superficies pleurales sin alteraciones. Corazón de tamaño normal. Válvula aórtica protésica tipo TAVI, no se observa colecciones periprotésicas.. Calcificaciones del plano valvular mitral y de las coronarias. Pericardio fino. Tronco de la arteria pulmonar mide 27 mm. Aorta torácica de calibre normal. Disminución acentuada de calibre de la aorta abdominal suprarrenal (hasta 4.8 mm) en el segmento de aproximadamente 3 cm de longitud. Extensas placas de ateroma calcificadas y no calcificadas de la aorta, algunas con bordes irregulares. No se observan linfonodos mayores de 10 mm. Esqueleto tóracico sin lesiones traumáticas ni destructivas. Pequeña hernia hiatal por deslizamiento.
IMPRESIÓN: Ateromatosis aortocoronaria. Estenosis acentuada de la aorta abdominal suprarrenal.